Informe de TC de tórax
Hallazgos: Árbol tráqueo bronquial principal permeable. Traqueocele lateral derecho. Enfisema pulmonar severo, de distribución preferente centrolobulillar , relativamente homogéneo, aunque con predominio en lóbulos superiores. No se observan nódulos mayores a 3 mm. Superficies pleurales y pericardio sin alteraciones. Corazón de tamaño normal. Grandes vasos del mediastino de trayecto y calibre normales. Calcificación parietal leve del arco aórtico y aorta ascendente. Ganglios mediastínicos en la región subcarinal, de hasta 10 mm, y en hilio pulmonar derecho. Tiroides aumentada de tamaño, de aspecto nodular. Espondilosis dorsal.
Impresión: Enfisema pulmonar severo. Bocio nodular. Adenopatías subcarinales, y en hilio derecho, inespecíficas.